Tomografía computada de tórax

Descripción de hallazgos:
Vía aérea central permeable. Persiste condensación y atelectasia parcial de língula y lóbulo inferior derecho y de todo el lóbulo inferior izquierdo. El derrame pleural bilateral no muestra variaciones significativas. No se observa neumotórax. Grandes vasos mediastínicos y cámaras cardíacas sin cambios. Linfonodos mediastínicos de tamaño normal. Esofagostomía superior izquierda. No se observan colecciones mediastínicas. Tubo endoluminal desde el esófago distal hacia caudal y tubo paraesofágico derecho distal, ambos con extremo infradiafragmático. Catéter venoso yugular derecho con extremo insinuado en vena cava superior. Clips metálicos en el plano dérmico de la región cervical.

Impresión:
Examen sin cambios significativos respecto a estudio previo.